Informe de TC de tórax
Descripción de hallazgos: Árbol traqueo-bronquial principal permeable. Condensación de los segmentos basales del lóbulo inferior izquierdo. Y otra pequeña condensación segmento posterior del lóbulo superior derecho. Nódulo sólido de 11 mm, en segmento apical del lóbulo superior derecho, de bordes espiculados (27), otra de 8 mm hacia su aspecto más posterior, subpleural (26) y otros dos nódulos sólidos de bordes regulares de 5 y 4 mm en el segmento apical del mismo lóbulo (37 y 42) y uno de 3 mm de similares características en língula (69). Mínimo enfisema centro lobulillar en segmento medio y basal del pulmón derecho. Superficies pleurales y pericardio sin alteraciones. Corazón de tamaño normal. Grandes vasos mediastínicos de trayecto y calibre normales. No se observan linfonodos mediastínicos aumentados de tamaño. Esqueleto torácico sin lesiones traumáticas ni infiltrativas evidentes.
Impresión: Condensación en segmentos basales del lóbulo inferior izquierdo y opacidad subsegmentaria del segmento posterior del lóbulo superior derecho. Num erosos nódulos pulmonares, el del segmento superior derecho de aspecto sospechoso. Mínimo enfisema centrolobulillar.